Informe de TC de tórax
Hallazgos: Árbol traqueo-bronquial principal permeable. Atelectasia parcial de la língula. Múltiples focos de relleno alveolar y opacidades en vidrio esmerilado asociadas a nódulos centrolobulillares bilaterales, de distribución difusa, con predominio marcado en lóbulo medio y língula, y algo más pronunciadas en la porción inferior del lóbulo superior derecho y en lóbulo inferior derecho. Engrosamiento septal en la base pulmonar derecha. No se identifican nódulos de aspecto sospechoso. No hay signos de derrame pleural ni neumotórax. Corazón de tamaño normal. No se observa engrosamiento ni derrame pericárdico. Grandes vasos mediastínicos de trayecto y calibre conservados. Placas de ateroma mixtas aórticas y coronarias, de predominio hipodenso, con algunas pequeñas áreas ulceradas en aorta. No se identifican adenopatías hiliares ni mediastínicas. Catéter venoso central derecho con extremo distal en vena cava superior. No se observan lesiones óseas traumáticas ni destructivas en las porciones visibles del esqueleto. Pequeña hernia de Bochdalek izquierda. Quistes renales simples bilaterales. Clips quirúrgicos en lecho vesicular.
Impresión: Múltiples focos de relleno alveolar y opacidades en vidrio esmerilado asociadas a nódulos centrolobulillares, probablemente de origen inflamatorio-infeccioso, que por su distribución plantean el diagnóstico de una infección por micobacteria no tuberculosa. Ateromatosis calcificada aortocoronaria. Quistes renales simples bilaterales